Informe de TC de tórax
Descripción de hallazgos: Árbol tráqueo-bronquial principal permeable. Pulmones bien insuflados. Persisten nódulos en segmento apical de lóbulo superior derecho, uno de aspecto sólido con broncograma aéreo que mide 8mm y, otro nódulo en vidrio esmerilado que mide 7mm, ambos de similares características y tamaño con respecto al examen anterior. Nódulo en cisura mayor izquierda sin variaciones. No se observa derrame pleural. Grandes vasos mediastínicos de trayecto y calibre normal. Corazón de tamaño normal. Pericardio sin alteraciones No se observa linfonodos mediastínicos aumentados mayores a 10mm. Pequeña hernia hiatal por deslizamiento.
Impresión: Control de nódulos pulmonares, sin cambios con respecto al examen previo.